Informe de TC de tórax
Hallazgos: Árbol traqueobronquial principal permeable. No se observa focos de condensación ni nódulos pulmonares sospechosos. Han disminuido levemente las tenues opacidades en vidrio esmerilado de ubicación subpleural en lóbulos inferiores, persistiendo el engrosamiento intersticial intralobulillar de predominio posterior, respecto a previo. Sin panalización. Superficie pleural sin alteraciones. Corazón de tamaño normal. No se observa derrame pericárdico. Grandes vasos mediastínicos de trayecto y calibre normales. No se observa linfonodos mediastínicos aumentados de tamaño. Calcificaciones mamarias bilaterales y axilares izquierdas. Dilatación del esófago distal, sin cambios. No se observa lesiones óseas traumáticas evidentes.
Impresión diagnóstica: Enfermedad intersticial de patrón NSIP, en contexto de enfermedad de base, con leve disminución de las opacidades en vidrio esmerilado.